TC de tórax

Hallazgos:
Severo artefacto de movimiento respiratorio, que degrada la calidad de la imagen. Tráquea y bronquios principales permeables. No se observa imágenes sugerentes de fístula broncopleural. Extenso neumotorax derecho, con leve cantidad de líquido pleural. No se observa neumotórax a izquierda. Tubo pleural derecho con extremo al vértice del hemotórax. Severo enfisema pulmonar homogeneo paraseptal y centrolobulillar bilateral con algunas bulas en los vértices. Focos de condensación en los lóbulos inferiores. Nódulo sólido de 8 mm en el segmento superior del lóbulo inferior izquierdo. Estructuras del mediastino en linea media. Aorta permeable, con aneurisma de aorta abdominal infrarrenal parcialmente trombosado hacia la periferia, con un diámetro máximo aproximado de 52 mm. Aorta torácica de calibre conservado. Arteria pulmonar de calibre normal. Corazón de tamaño normal. Extenso enfisema de las partes blandas de la pared toracoabdominal. Moderado enfisema mediastínico. No se observa linfonodos mediastínicos aumentados de tamaño. Catéter venoso yugular derecho con extremo en vena cava superior. Sonda enteral con extremo infradiafragmático.

Impresión:
Hidroneumotórax derecho severo. Extenso enfisema de las partes blandas de la pared toracoabdominal y enfisema mediastínico. Enfisema pulmonar severo. Focos de condensación de los lóbulos inferiores, mayor a derecha. Aneurisma de aorta abdominal infrarrenal parcialmente trombosado. Nódulo pulmonar izquierdo de naturaleza indeterminada.